ANTECEDENTES CLÍNICOS:
Neumotórax post operatorio.

DESCRIPCIÓN DE HALLAZGOS:
Tráquea y bronquios permeables. Atelectasia parcial del lóbulo inferior izquierdo y bandas atelectásicas subsegmentarias bilaterales. Tubo de drenaje pleural en el tercio medio del hemitórax izquierdo. Mínimo neumotórax apical izquierdo. No se observa derrame en pleural. Aorta torácica y arteria pulmonar de calibre conservado. Corazón de tamaño normal. Cambios quirúrgicos de revascularización miocárdica. Aumento de densidad en el mediastino y escasas imágenes aéreas, de aspecto postquirúrgico. No se observan colecciones. Leve derrame pericárdico con grosor de hasta 8 mm. Suturas metálicas esternales. No se observan signos de dehiscencia. Enfisema de pared torácica inferior izquierda.

IMPRESIÓN:
Mínimo neumotórax apical izquierdo. Atelectasia parcial en el lóbulo inferior y bandas atelectásicas subsegmentarias bilaterales. Cambios quirúrgicos en el mediastino. Leve derrame pericárdico.